INFORME DE TC DE TÓRAX
DESCRIPCIÓN DE HALLAZGOS: Árbol tráqueo-bronquial principal permeable. Grandes vasos mediastínicos de trayecto y calibre normal. Pulmones bien insuflados, sin imágenes de condensación, nódulo de 3 mm basal medial del LID, en retrospectiva ya presente en estudio previo y sin variación. No se observa derrame pleural. No se observa linfonodos mediastínicos aumentados de tamaño. Corazón de tamaño normal. Estructura ósea sin alteraciones significativas.
IMPRESIÓN: Examen sin hallazgos sugerentes de diseminación torácica. Nodulillo del LID, estable respecto a estudios previos, probablemente benigno